TC de tórax

Descripción de hallazgos:
Vía aérea central permeable. Pulmones bien insuflados, de volumen y arquitectura normal, tanto en lóbulo superior como inferior derecho se observa opacidades centro - lobulillares agrupadas en vidrio esmerilado, no se observa alteración difusa de la densidad del parénquima. En mediastino no se evidencia adenopatías, remanente del timo de tamaño normal para la edad. No se evidencian lesiones óseas. Etructuras vasculares mayores y corazón sin alteraciones.

Impresión:
Focos de bronquiolitis en campo pulmonar derecho.